HALLAZGOS:
Árbol tráqueo-bronquial principal permeable. Los focos de condensación visibles en radiografías han evolucionado a extensas cavitaciones pulmonares de hasta 7 cm de diámetro, con paredes gruesas, que ejercen cierto efecto de masa en parénquima y bronquios adyacentes, asociado a engrosamiento del intersticio peribroncovascular.y áreas de vidrio esmerilado perilesional, que comprometen todos los lóbulos pulmonares, siendo de mayor tamaño en lóbulo superior e inferior derecho. Además hay otros focos de condensación más pequeños, de hasta 17 mm con pequeñas cavitaciones y áreas en vidrio esmerilado, en lóbulo medio y lóbulo inferior izquierdo. Granulomas calcificados bilaterales. Leve derrame pleural derecho. Aterosclerosis aórtica. Dilatación del tronco de la arteria pulmonar de 34 mm. Corazón de tamaño normal. Linfonodos mediastínicos levemente aumentados de tamaño. Opacidades lineales de aspecto atelectásico en segmentos basales posteriores del lóbulo inferior izquierdo. Se observa hígado disminuido de tamaño, con hipertrofia relativa del lóbulo izquierdo, de contornos lobulados, sugerente de daño hepático crónico.

IMPRESIÓN:
Neumonia multifocal cavitada. Leve derrame pleural derecho. Aumento de calibre del tronco de la arteria pulmonar. Signos de daño hepático crónico.